TC DE TÓRAX

DESCRIPCIÓN DE HALLAZGOS:
Examen técnicamente adecuado, con buena opacificación de la arteria pulmonar y sus ramas. No se observan defectos de llene en el árbol arterial pulmonar compatibles con trombos. Tronco de la arteria pulmonar de 22 mm de diámetro. Cámaras cardiacas de tamaño conservado, con relación VD/VI < 1. Grandes vasos mediastínicos sin alteraciones. Como variante anatómica se identifica emergencia de la arteria vertebral izquierda directamente desde el cayado aórtico. Placas ateromatosas a nivel del cayado aórtico y vasos supra aórticos. La masa ubicada en el segmento posterior del LSD presenta disminución de su tamaño, actualmente mide 33 mm, asociado a presencia de engrosamiento del intersticio, no visualizado en examen previo, lo cual puede reflejar linfangitis carcinomatosa. Resto del parénquima pulmonar sin cambios significativos. Las adenopatías prevasculares y paraaorticas impresionan de mayor tamaño respecto a examen previo. Las adenopatías paratraqueales derechas inferiores impresionan de discreto menor tamaño, actualmente miden en su conjunto 39 mm, persistiendo la estenosis a nivel de la tráquea en su segmento distal y a nivel del bronquio fuente derecho, con signos de necrosis, sin cambios significativos respecto al examen previo. Las adenopatías subcarinales e hiliares derechas no presentan cambios significativos en su tamaño. El conglomerado de adenopatías supraclavicular derecho, de aspecto masiforme y necrótico presenta, mayor tamaño respecto al examen previo. Actualmente mide hasta 41 x 33 mm en sus ejes mayores. Ya no se observa el derrame pleural Derrame pericárdico leve. Esqueleto torácico sin lesiones traumáticas ni infiltrativas evidentes.

IMPRESIÓN DIAGNÓSTICA:
Examen sin evidencias de tromboembolismo pulmonar. Masa pulmonar en LSD de aspecto neoplásico, con leve disminución de su tamaño, con signos estabilidad (disminución en el tamaño de masa en LSD, aumento de tamaño de las adenopatías prevasculares y paraaorticas, leve disminución de las adenopatías paratraqueales) Signos de linfangitis carcinomatosa derecha. Derrame pericárdico leve. Ya no se observa derrame pleural derecho, visualizado en examen previo. Resto del examen sin cambios significativos.